DESCRIPCIÓN DE HALLAZGOS:
Se logra adecuado contraste a nivel de arteria pulmonar y ramas segmentarias. No se observan defectos de llene sugerentes de trombos. Arteria pulmonar a nivel de la bifurcación es de calibre normal (25mm). Cámaras cardiacas de tamaño normal, sin desviación septal, con relación VD/VI menor a 1. Grandes vasos mediastínicos de trayecto y calibre normal. Árbol tráqueo-bronquial principal permeable. Pulmones bien insuflados. Se identifica opacidades centrolobulillares en vidrio esmerilado, algunas con disposición en “árbol en brote” en segmentos medial del lóbulo medio y superior y basal medial del lóbulo inferior derecho. Atelectasias subsegmentarias bibasales. No se observa derrame pleural. No se observa linfonodos mediastínicos aumentados de tamaño. Cálculos en vesícula biliar.

IMPRESIÓN:
Examen sin evidencias de tromboembolismo pulmonar. Opacidades en vidrio esmerilado derechas, probablemente de origen infeccioso. Colelitiasis